Hallazgos: Arbol tráqueo bronquial principal permeable. No se observan focos de condensación. Bandas lineales atelectásicas bibasales. Dos nódulos menores de 4 mm. en el segmento apicoposterior del lóbulo superior izquierdo y en el basal lateral del lóbulo inferior izquierdo. Nódulo de 5 mm. en el segmento superior del lóbulo inferior derecho. Nódulos pulmonares menores de 4 mm. en el lóbulo superior derecho. Pequeña bula apical derecha de 13 mm. No se observa derrame pleural ni pericárdico. Grandes vasos mediastínicos de calibre normal. Numerosas adenopatías mediastínicas paratraqueales, pre-vasculares, para-aórticas, sub-aórticas, subcarinales y para-esofágicas de hasta 17 mm. de diámetro mayor. Adenopatía cervicales izquierdas de hasta 11 mm. Esqueleto óseo sin alteraciones relevantes.
Impresión diagnóstica: Adenopatías mediastínicas de aspecto secundario. Nódulos pulmonares menores de 4 mm., de naturaleza indeterminada. Bandas lineales atelectásicas bilaterales.